TC de tórax

Hallazgos:
Árbol traqueobronquial principal permeable. Focos de relleno alveolar parcheados bilaterales, de predominio peribroncovascular y subpleural, asociado a leve dilatación bronquial de los segmentos comprometidos. Se identifican múltiples nódulos pulmonares sólidos bilaterales de hasta 6 mm, el mayor de ellos ubicados en el segmento apical del lóbulo inferior derecho, (imagen 195). Derrame pleural bilateral, de leve mayor magnitud a derecha, con atelectasias pasivas subsegmentarias bibasales. Corazón levemente aumentado de tamaño a expensas de las cámaras cardíacas izquierdas. Mínima cantidad de líquido pericárdico. Grandes vasos mediastínicos de calibre y trayecto conservados. Placas de ateroma calcificadas en los vasos supraaórticos en la aorta torácica y arterias coronarias. Adenopatías paratraqueales bilaterales de hasta 14 mm en su eje corto. También se identifican adenopatías hiliares bilaterales de hasta 11 mm. Esqueleto torácico sin evidencia de lesiones óseas de aspecto agresivo.

Impresión:
Focos de relleno alveolar parcheados bilaterales, asociado a adenopatías mediastínicas e hiliares y algunos nódulos pulmonares que pueden estar en contexto de una neumonía organizativa. Derrame pleural bilateral levemente mayor a derecha. Cardiomegalia leve. Ateromatosis de vasos supraaórticos, aorta y de arterias coronarias.